INFORME DE TC DE TÓRAX

HALLAZGOS:
La masa pulmonar derecha retráctil persiste de similar morfología y tamaño, mide actualmente 14 x 36 mm en el plano axial versus 15 x 35 mm en examen previo. Persiste atelectasia del lóbulo medio. No han aparecido nódulos pulmonares ni focos de condensación. Moderado enfisema pulmonar centrolobulillar y paraseptal leve, de similar cuantía. Superficies pleurales y pericárdica, sin alteraciones. Corazón de tamaño normal. Grandes vasos mediastínicos permeables y de calibre normal. Menor tamaño de la vena yugular interna izquierda, posiblemente en contexto de trombosis antigua. Arterias bronquiales derechas prominentes. Placas de ateroma hipodensas en aorta descendente. No se observan linfonodos mediastínicos ni hiliares aumentados de tamaño conservado. No se han aparecido lesiones óseas destructivas.

IMPRESIÓN:
Control de masa pulmonar derecha, estable en tamaño y morfología. Resto del examen sin nuevos hallazgos de relevancia que consignar.